HALLAZGOS: Insuflación pulmonar adecuada. Ha desaparecido el pequeño foco de condensación en el segmento anterior del lobulo superior derecho y ha aparecido otro en el parénquima adyacente, asi como en el segmento basal posterior del LID. Los pequeños nódulos pulmonares visibles en examen previo no han variado. Enfisema pulmonar. Árbol traqueo bronquial permeable. No se observan linfonodos mediastínicos aumentados de tamaño. Cámaras cardiacas de tamaño normal. Calcificaciones en las paredes aórticas y de la válvula aórtica. Calcificaciones en arterias coronarias.
IMPRESIÓN: Pequeños nódulos pulmonares estables en tamaño. Pequeños foco de condensación en el segmento anterior del lóbulo superior derecho y en segmento basal posterior del LID, de posible etiología infecciosa.